TC de tórax
Hallazgos: Vía aérea principal permeable. No se observa focos de condensación. Imagen quística pulmonar de 16 mm en el segmento basal posterior del lóbulo inferior izquierdo, inespecífica. Osificaciones dendriformes periféricas en los lóbulos inferiores. Opacidad pulmonar focal periférica poco definida en el segmento apical del lóbulo superior derecho, de aproximadamente 16 mm. Nódulo sólido de 4 mm en el segmento anterior del lóbulo superior izquierdo (imagen 70). No se observa derrame pleural. Grandes vasos mediastínicos permeables y de calibre normal, con escasas placas de ateroma aórticas y en tronco arterial braquiocefálico. En particular no se identifica várices esofágicas. Corazón de tamaño normal. Linfonodos mediastínicos de tamaño normal. Pequeña imagen hipodensa de 5 mm en el lóbulo tiroideo derecho, posiblemente quiste coloideo. Pequeña hernia diafragmática posterior derecha con contenido adiposo. Esqueleto torácico sin lesiones destructivas.
Impresión diagnóstica: Opacidad pulmonar focal en el lóbulo superior derecho, de naturaleza indeterminada. Se sugiere controlar en 3 meses. Osificaciones dendriformes bilaterales. Pequeño nódulo pulmonar izquierdo de naturaleza indeterminada. Ateromatosis leve aórtica y de troncos supraaórticos.